Informe de TC de tórax
Hallazgos: Leve artefacto por movimiento respiratorio, lo que degrada la calidad de la imagen. Árbol traqueo-bronquial principal permeable. No se observa imágenes de condensación ni nódulos sospechosos. Reticulado basal derecho asociado a algunas bronquiectasias por tracción y panalización. Granulomas calcificados bilaterales menores de 3 mm, inespecíficos. Superficie pleural y pericardio sin alteraciones. Corazón de tamaño normal. Grandes vasos mediastínicos de trayecto y calibre normales. Ateromatosis cálcica aortica y de vasos supraaórticos. Calcificaciones del arco de la vena ázigos. Defectos de llene en el territorio vascular pulmonar que compromete en arterias de ambos lóbulos inferiores compatibles con trombos. No se observa linfonodos mediastínicos ni axilares aumentados de tamaño. Esqueleto torácico sin lesiones traumáticas ni infiltrativas evidentes. Calcificaciones periarticulares glenohumerales. Esófago dilatado con paredes delgadas, con contenido líquido en su interior y disminución marcada del calibre a nivel de la unión gastroesofágica. En relación a la curvatura menor, se observa engrosamiento parietal, con imágenes irregulares hipodensas en su interior, de aspecto neoplásico. Quiste renal derecho de 12 mm, de aspecto simple.
Impresión: Esófago dilatado con contenido liquido asociado a disminución de calibre en la unión gastroesofagica y engrosamiento parietal gástrico de aspecto neoplásico. Hallazgos compatibles con tromboembolismo pulmonar, sin signos de sobrecarga derecha. Fibrosis focal basal derecha. Ateromatosis aortica y de vasos supraaórticos.